Informe de TC de tórax
Descripción de hallazgos: Se obtiene adecuado contraste a nivel de arteria pulmonar. Existe defecto de llene endoluminal en la arteria pulmonar interlobar derecha, que se extiende hacia las ramas segmentarias basales del LID. Además se ve otro defecto de llene endoluminal en la arteria para los segmento basales anteromedial y lateral del LII. Ambos defectos de llene compatibles con trombos. El diámetro de la arteria pulmonar es de calibre normal, mide 24 mm. La relación entre el diámetro del ventrículo derecho y el diámetro del ventrículo izquierdo es menor a 1, tampoco se ve desviación del tabique interventricular hacia la izquierda. Aorta de trayecto y calibre normales. Cavidades cardíacas de características habituales. No observo linfonodos mediastinicos aumentados de tamaño. Tráquea y bronquios principales permeables. Bandas atelectásicas planas bibasales. Condensación asociado a pequeño derrame pleural y disminución de volumen en los segmentos basales del lóbulo inferior izquierdo. Pequeña hernia hiatal por deslizamiento.
Impresión diagnóstica: Tromboembolismo pulmonar agudo bilateral, sin signos de sobrecarga ventricular actual. Condensación basal izquierda asociada a pequeño derrame pleural. Bandas atelectásicas planas bilaterales.